Descripción de hallazgos: Arbol tráqueo bronquial principal permeable. Los nódulos pulmonares han aumentado de tamaño, a modo de ejemplo un nódulo basal derecho periférico de 7.4 mm actualmente mide 10 mm, otro basal izquierdo de 6.7 mm, mide 8 mm, y uno adyacente de 4 mm, mide 6 mm No se identifica linfonodos mediastínicos aumentados de tamaño. Corazón de tamaño normal. Pericardio sin alteraciones. Engrosamiento pleural basal izquierdo con calcificaciones, sin cambios con respecto a examen previo. Mastectomía radical izquierda. No se observan lesiones óseas en esquelete torácico de aspecto lítico. Nefrolitiasis derecha de 4 mm., no obstructiva.
Impresión: Aumento de tamaño de los nódulos pulmonares en control.